TC de tórax

Hallazgos:
Árbol traqueo-bronquial principal permeable. Leve dilatación bronquial en lóbulo superior izquierdo y lóbulos inferiores. Focos de atenuación en vidrio esmerilado parcheados en lóbulo medio, língula y lóbulo inferior izquierdo, de predominio peribroncovascular. No se observa condensaciones. Discreto retículo subpleural, de predominio en las bases, asociado a algunas bronquiolectasias por tracción, sin panal. Nódulo pulmonar de 5 mm en el segmento basal posterior del LII (Imagen 181). No se observa derrame pleural. Corazón de tamaño normal. Pericardio sin alteraciones. Calcificaciones en arterias coronarias. Grandes vasos mediastínicos permeables. Ateromatosis marginal de la aorta. No se observa linfonodos mediastínicos aumentados de tamaño. Esqueleto torácico sin lesiones traumáticas ni destructivas, con algunos cambios degenerativos multisegmentarios. Pequeño cuerpo óseo corticado en el canal raquídeo a nivel de T11, posiblemente degenerativo. Nódulos tiroideos hipodensos, bilaterales, de hasta 10 mm. Pequeña hernia hiatal por deslizamiento.

Impresión:
Pequeño nódulo pulmonar del lóbulo inferior izquierdo, de naturaleza indeterminada. Signos incipientes de enfermedad pulmonar difusa. Focos de vidrio esmerilado peribroncovasculares, que pueden estar en contexto inflamatorio o ser parte de la enfermedad pulmonar difusa. Bronquiectasias bilaterales. Nódulos tiroideos. Ateromatosis aortocoronaria. Pequeña hernia hiatal.